TC de tórax
Hallazgos: Se logra adecuado contraste a nivel de arteria pulmonar y ramas segmentarias. No se observa defectos de llene sugerentes de trombos. Arteria pulmonar a nivel de la bifurcación de calibre normal. Cámaras cardiacas de tamaño normal, sin desviación de septo y con relación VD/VI menor a 1. Calcificaciones coronarias. Pericardio sin alteraciones. Aorta de calibre normal, con placas de ateroma parietales parcialmente calcificadas. Masa pulmonar que compromete los segmentos anterior y apicoposterior del lóbulo superior izquierdo, de mayor tamaño, con un diámetro de 89 x 60 mm (78 x 51 mm previamente). La lesión contacta la pared torácica anterior, compromete las ramas de la arteria pulmonar y bronquios de dicho lóbulo, sin cambios, e impresiona infiltrar el bronquio fuente izquierdo. Resto del árbol tráqueo-bronquial principal permeable. No se observa imágenes de condensación. Ha aparecido un nódulo pulmonar sólido de 15 mm en el segmento basal anteromedial del LII. Moderado enfisema paraseptal y centrolobulillar bilateral. Algunas opacidades reticulares y en vidrio esmerilado finas periféricas pulmonares bilaterales. Pleura sin alteraciones. Adenopatía paracardiaca izquierda de 12 mm, junto a múltiples adenopatías mediastínicas de pequeño tamaño, otras adenopatías mamaria izquierda de 5 mm y axilar derecha de 11 mm, de leve menor tamaño. Esqueleto óseo sin lesiones destructivas.
Impresión: Examen sin evidencias de tromboembolismo pulmonar. Masa pulmonar izquierda de mayor tamaño, con compromiso broncovascular, ya visualizado en examen previo. Nódulo pulmonar en el segmento anteromedial del LII, de reciente aparición. Enfisema pulmonar moderado y signos de enfermedad pulmonar intersticial leve. Adenopatías mediastínicas y axilar derecha.